Informe de TC de tórax

Antecedentes clínicos:
Cáncer de colon III operado más quimioterapia. Se compara con examen de diciembre de 2016.

Hallazgos:
Vía aérea principal permeable. No se observa focos de condensación. Enfermedad pulmonar difusa caracterizada por opacidades en vidrio esmerilado periféricas bilaterales, algunas imágenes en banda subpleurales en los lóbulos superiores, opacidades reticulares con engrosamiento septal en las bases y bronquiolectasias por tracción, hallazgos que no estaban presentes en examen previo. Pequeños nódulos calcificados basales derechos sin cambios. Nódulo sólido del segmento basal lateral del lóbulo inferior derecho de 6 mm, sin cambios significativos. Bronquiectasias cilíndricas y bandas parenquimatosas en el segmento lateral del lóbulo medio, sin cambios. No se observa derrame pleural. Grandes vasos del mediastino permeables. Calcificaciones parietales aórticas y en troncos supraaórticos, estos últimos elongados. Corazón de tamaño conservado, no se observa derrame pericárdico. Linfonodos mediastínicos de tamaño normal. Reservorio quimioterapia en hemitórax derecho con catéter con extremo distal insinuado en aurícula derecha. Esqueleto torácico sin lesiones infiltrativas, leve disminución de altura del la porción superior del cuerpo vertebral T12. Fracturas costales anteriores bilaterales, varias con signos de consolidación en evolución. Tiroides discretamente aumentada de tamaño, con pequeño nódulo hipodenso a izquierda.

Impresión:
Pequeño nódulo pulmonar del lóbulo inferior derecho, estable. Enfermedad pulmonar difusa con algunos elementos de fibrosis, posiblemente secundaria a toxicidad por drogas. Ateromatosis aórtica.